TC de tórax
Hallazgos: Árbol traqueobronquial principal permeable. No se observan focos de condensación ni nódulos pulmonares de aspecto sospechoso. Finas bandas atelectásicas subsegmentarias en la base pulmonar derecha y en la língula. Granuloma calcificado de 6 mm en el segmento basal posterior del lóbulo inferior derecho (imagen 238), sin significado patológico. Imagen aislada de enfisema centrolobulillar en el lóbulo inferior derecho. Grandes vasos mediastínicos de calibre conservado. El tronco de la arteria pulmonar mide 28 mm, con relación aorta ascendente/ tronco de la arteria pulmonar menor a 1. Corazón de tamaño conservado, sin derrame pericárdico. Sin adenopatías en el mediastino. No se observan lesiones óseas de aspecto agresivo.
Impresión: Enfisema pulmonar centrolobulillar leve a derecha. Finas bandas atelectásicas subsegmentarias lingular y basal derecha.